HALLAZGOS: Árbol traqueo-bronquial principal permeable. Tenue vidrio esmerilado difuso en el pulmón derecho, con mayor compromiso del lóbulo inferior, que no estaba presente en control previo. Otras imágenes aisladas de vidrio esmerilado en el lóbulo inferior izquierdo. No se observan imágenes de condensación. Pequeño nódulo pulmonar de 3 mm en el segmento apical del lóbulo superior derecho. No se observa nódulos de morfología sospechosa. No se observa derrame pleural. Superficie pleural y pericardio sin alteraciones. Corazón de tamaño normal. Dilatación de la aorta ascendente, mide 42 mm. Arteria pulmonar de calibre normal. Ateromatosis calcificada aortocoronaria. No se observan adenopatías mediastínicas. No se observa lesiones óseas traumáticas ni destructivas en esqueleto torácico. Espondilosis en columna dorsal. Muy pequeña hernia hiatal por deslizamiento. Pequeñas imágenes focales hepáticas hipodensas de aspecto quístico.
IMPRESIÓN: Vidrio esmerilado difuso pulmonar derecho, inespecífico, pudiera ser de origen inflamatorio, parece menos probable hemorragia alveolar. Dilatación de aorta ascendente. Ateromatosis aortocoronaria. Muy pequeña hernia hiatal.